INFORME DE TC DE TÓRAX
DESCRIPCIÓN DE HALLAZGOS: Examen limitado por artefactos de movimientos respiratorios, lo que limita la evaluación de ramas subsegmentarias en lóbulos inferiores. Se tiene un adecuado contraste de la arteria pulmonar y sus ramas. El tronco de la arteria pulmonar mide 3.3 cm de diámetro. Se identifica trombo en rama ascendente izquierda a nivel de la bifurcación que se extiende por ramas segmentarias del lóbulo superior. Arbol traqueo bronquial principal permeable con tubo endotraqueal ubicado a 4.5 cm de la carina. Aorta de calibre normal. Corazón aumentado de tamaño, relación ventrículo izquierdo, ventrículo derecho 2 es a 1. No observo linfonodos mediastínicos aumentados de tamaño. Focos de condensación bibasales, mayor en segmento basal del lóbulo inferior derecho. Derrame pleural de escasa cuantía bilateral.
IMPRESIÓN: TEP agudo a nivel de la bifurcación de la rama ascendente izquierda, con compromiso segmentario de ramas del lóbulo superior. Cardiomegalia. Focos de condensación bibasales, asociados a mínimo derrame pleural.